HALLAZGOS: Vía aérea principal permeable. No se observan focos de condensación. Pequeños nódulos pulmonares bilaterales de hasta 4 mm. Atelectasias subsegmentarias en lóbulos superiores. No se observa derrame pleural. Grandes vasos mediastínicos de calibre conservado, con algunas calcificaciones parietales aórticas y en troncos supraaórticos. Corazón de tamaño normal. Calcificaciones de arterias coronarias. Linfonodos mediastínicos de tamaño normal. No se observa adenopatías axilares. Engrosamiento del plano cutáneo de la región mamaria izquierda, posiblemente cambios post tratamiento. Esqueleto torácico sin lesiones destructivas.
IMPRESIÓN: Pequeños nódulos pulmonares bilaterales de naturaleza indeterminada. Ateromatosis aortocoronaria y de troncos supraaórticos.